Tomografía computada de tórax
Descripción de hallazgos: Árbol tráqueo-bronquial principal permeable. Grandes vasos mediastínicos de trayecto y calibre normal. Arteria pulmonar mide 26 mm, aorta ascendente mide 32 mm, y descendente mide 22 mm. Pulmones bien insuflados, sin imágenes de condensación. Pequeño nódulo de 6 mm en segmento superior de LID. Nódulo de 3 mm en segmento anterior del LSI. Nódulo de 4mm en segmento apical del LSD. No se observa derrame pleural. No se observa linfonodos mediastínicos aumentados de tamaño. Corazón de tamaño normal.
Impresión: Nódulos pulmonares de naturaleza indeterminada.